TC de tórax

Descripción de hallazgos:
Vía aérea principal permeable. No se observa focos de condensación. Enfisema centrolobulillar bilateral, algo mayor a izquierda Bronquiectasias quísticas en el segmento Apicoposterior del lóbulo superior izquierdo. Nódulos y masas pulmonares en número mayor a 10, la de mayor tamaño de límites mal definidos y bordes espiculados, rodeada de un halo en vidrio esmerilado, ubicada en el segmento posterior del lóbulo inferior derecho, que mide aproximadamente 31 mm. Opacidades reticulares periféricas pulmonares derechas, inespecíficas. No se observa derrame pleural. Aumento de calibre de la aorta ascendente hasta 40 mm. El tronco de la arteria pulmonar mide 31 mm. Aumento de tamaño de las cámaras cardiacas derechas. Linfonodos supraclaviculares izquierdos de hasta 11 mm. Linfonodos paraaórticos derechos de 8 mm. Reservorio en pared torácica anterior izquierda con catéter con extremo en vena braquiocefálica izquierda. Pequeña hernia hiatal por deslizamiento.

Impresión:
Nódulos y masas pulmonares bilaterales compatibles con implantes secundarios. Adenopatías supraclaviculares izquierdas y paraórticas derechas. Enfisema pulmonar. Bronquiectasias quísticas en lóbulo superior izquierdo. Dilatación de aorta ascendente. Leve aumento de calibre del tronco de la arteria pulmonar.